Tomografía computada de tórax

Hallazgos:
Tráquea y bronquios principales permeables. Tenue engrosamiento parietal bronquial y bronquiolar difuso. Secreciones traqueales. No se identifican focos de condensación. Nódulos pulmonares calcificados bilaterales, benignos. Moderada cantidad de enfisema centrolobulillar mayor en lóbulos superiores. Enfisema paraseptal sustancial con bullas apicales derechas de hasta 26 mm. No se identifica derrame pleural ni pericárdico. Engrosamiento nodular pleuroparenquimatoso apical derecho de 14 mm adyacente a bula. Corazón de tamaño normal. Grandes vasos mediastínicos permeables y de calibre conservado. No se observan linfonodos mediastínicos, hiliares ni axilares aumentadas de tamaño. Sin lesiones óseas de carácter agresivo.

Impresión diagnóstica:
No se identifica diseminación torácica de primario conocido. Enfisema pulmonar. Opacidad nodular pleuroparenquimatosa apical derecha, inespecífica.